TC de tórax

Hallazgos:
Vía aérea principal permeable. No se observa focos de condensación. No se identifica nódulos pulmonares mayores de 5 mm. Superficie pleural lisa, sin derrame. Grandes vasos mediastínicos de calibre normal. No se observa adenopatías. Esqueleto torácico sin lesiones traumáticas o destructivas.

Impresión diagnóstica:
Sin evidencias de diseminación secundaria.